INFORME DE TC DE TÓRAX
HALLAZGOS: Traquea y bronquios principales permeables y de calibre conservado. En el parénquima pulmonar se observan varios pequeños nódulos, el mayor de ellos ubicado en el segmento lateral del lóbulo inferior derecho, de 5 mm. No se observan focos de condensación. Grandes vasos de configuración y calibre normal. Ateromatosis aórtica y de arterias coronarias. Gruesa calcificación parietal en el origen de la arteria subclavia izquierda. Tronco de la arteria pulmonar de calibre conservado. Corazón de tamaño normal. No se observan linfonodos hiliares o mediastínicos aumentados de tamaño. Glándulas supra renales normales.
IMPRESIÓN DIAGNÓSTICA: Nódulos pulmonares de naturaleza indeterminada. Ateromatosis aórtica y de arterias coronarias.